Tomografía computada de tórax
Hallazgos: Árbol tráqueo-bronquial principal permeable. Pulmones sin imágenes de condensación. Pequeños nódulos pulmonares menores a 4 mm en el segmento posterior del lóbulo superior derecho, uno cisural izquierdo y en el segmento superior del lóbulo inferior izquierdo. Atelectasias subsegmentarias basal izquierda y en la língula. Grandes vasos mediastínicos de trayecto y calibre normal. Ateromatosis cálcica de arco aórtico y válvula aórtica. No se observa derrame pleural ni derrame pericárdico. No se observa linfonodos mediastínicos aumentados de tamaño. Corazón de tamaño normal. Ascenso del hemidiafragma izquierdo. Hernia hiatal. Tornillos de fijación a nivel de la columna cervical alta. Esqueleto óseo sin lesiones de aspecto infiltrativas.
Impresión diagnóstica: Ateromatosis aórtica. Hernia hiatal.